Hallazgos:
Examen técnicamente limitado por artefacto de movimiento. Se ha retirado tubo endotraqueal y vía venosa yugualar derecha. Persiste sonda enteral con extremo distal en primera porción del duodeno. Suturas metálicas de esternotomía, continuas y corchetes en pared torácica anterior. Árbol traqueo-bronquial permeable. Persisten focos de condensación bibasales, de menor cuantía respecto a examen previo. No se identifica derrame pleural. Engrosamiento pericárdico y leve cantidad de líquido en mediastino anterior, posiblemente en contexto postquirúrgico, sin cambios. No se identifican colecciones medastínicas. Corazón aumentado de tamaño, con dilatación del tronco de la arteria pulmonar hasta 39 mm, como signos de hipertensión pulmonar. Prótesis valvular aortica, tubo denso de reemplazo de la raíz aórtica y electrodos de estimulación epicárdica, sin cambios. Adenopatía paraortica izquierda de 13 mm, de aspecto reactivo.

Impresión diagnóstica:
Focos de condensación bibasales, de menor cuantía respecto a examen previo. Resto del examen sin cambios significativos. .